Informe de TC de tórax
Descripción de hallazgos: Tráquea y bronquios principales permeables. Múltiples focos de aumento de la densidad en vidrio esmerilado de distribución centro lobulillar. Focos de relleno alveolar, algunos de configuración perilobulillar, comprometiendo los segmentos basales de ambos lóbulos inferiores y el segmento lingular inferior, asociados a disminución de volumen. No observo derrame pleural. En el mediastino no se demuestra adenopatías. Reservorio de quimioterapia en pared torácica superior izquierda, catéter con extremo distal a nivel de la vena cava superior. Vasos mediastínicos de calibre normal. Corazón de tamaño norma, derrame pericárdico laminar.
Impresión: Pequeño nódulos centrolobulillares en vidrio esmerilado y focos de condensación de predominio en lóbulos inferiores, más probablemente corresponden a focos neumónicos asociados a bronquiolitis infecciosa.